Tomografía computada de tórax
Hallazgos: Arteria pulmonar y sus ramas intrapulmonares de calibre y trayecto normal. No hay defectos que sugieran tromboembolismo actual. Aorta torácica de calibre normal con escasa calcificación parietal. Corazón de tamaño conservado, sin dilatación del ventrículo derecho. Escasa calcificación de arterias coronarias. No observo adenopatías mediastínicas. Tráquea y bronquios principales permeables. Opacidad retráctil en el vértice pulmonar derecho asociado a bronquiectasias por tracción y retracción de la pleura de aspecto secuelar. No observo derrame pleural ni neumotórax. Pericardio fino, sin derrame.
Impresión: Examen negativo para tromboembolismo pulmonar actual.